TC DE TÓRAX

HALLAZGOS:
Tráquea y bronquios principales permeables. En el lóbulo medio se observa tres nodulos lineales, dos paracisurales, miden 3 a 4 mm. y no se encuentran calcificados. No observo áreas de condensación ni signos de compromiso intersticial. No observo adenopatías mediastínicas. Grandes vasos del mediastino de calibre normal. Corazón de tamaño normal, no hay alteraciones en el pericardio. No hay signos de derrame pleural.

IMPRESIÓN:
Tres pequeños nódulos pulmonares, de aspecto mas probablemente benigno.